TOMOGRAFÍA COMPUTADA DE TÓRAX

DESCRIPCIÓN DE HALLAZGOS:
Vía aérea principal permeable. Engrosamiento de las paredes bronquiales bilateral. Persiste leve disminución de calibre del bronquio intermedio y algunas bronquiectasias en el lóbulo superior derecho. Enfisema paraseptal bilateral en los lóbulos superiores. No se observa imágenes de condensación. Ha desaparecido la opacidad pulmonar del segmento basal anteromedial del lóbulo inferior izquierdo y las pequeñas imágenes nodulares centrolobulillares del mismo lóbulo. Los restantes nódulos pulmonares previamente descritos no han variado en número ni tamaño, en particular, la imagen nodular espiculada con broncograma aéreo del lóbulo inferior derecho persiste de similar tamaño que en examen previo, mide 12 mm. Han aparecido algunas densidades nodulares centrolobulillares en el lóbulo inferior derecho. No se observa derrame pleural ni neumotórax. Algunos focos de engrosamiento pleural en los lóbulos superiores asociado cambios fibrosos corticales. Grandes vasos mediastínicos de trayecto y calibre conservados. Corazón de tamaño normal. Linfonodos mediastínicos de tamaño normal.

IMPRESIÓN:
Desaparición de la opacidad parenquimatosa del lóbulo inferior izquierdo. Nódulos pulmonares sin cambios. Uno de los nódulos, ubicado en el LID, es espiculado y se recomienda mantener en control. Engrosamientos pleuropulmonares de los lóbulos superiores que plantea el diagnóstico de fibroelastosis pleuropulmonar. Enfisema pulmonar.